HALLAZGOS: Árbol tráqueo-bronquial principal permeable. Grandes vasos mediastínicos de trayecto y calibre normal. Placas ateromatosas en las paredes aorticas, algunas calcificadas. Pulmones bien insuflados, sin sombras de condensación ni nódulos. No se observa derrame pleural. No se observa linfonodos mediastínicos aumentados de tamaño. Corazón de tamaño normal. Calcificaciones en arterias coronarias. Discreto aumento de tamaño del lobulo tiroideo izquierdo, con pequeño nodulo hipodenso de 5 mm Nodulo hipodenso de 2,4 cm en la glándula SSRR izquierda.
IMPRESIÓN DIAGNÓSTICA: Ateromatosis calcica aortica y coronaria. Bocio. Nodulo de la glándula SSRR izquierda.